Descripción de hallazgos:
Tráquea y bronquios principales permeables. Pulmones bien expandidos, con evidencias de moderado enfisema, nódulo de 6 mm. basal lateral del lóbulo inferior derecho. Corazón y vasos del mediastinico de calibre y trayecto normal. No observo adenopatías, numerosos linfonodos de menos de 6 mm. en ubicación paratraqueal y subcarinal.

Impresión:
Moderado enfisema pulmonar. Nódulo indeterminado del lóbulo inferior derecho, que se sugiere controlar.